Tomografía computada de tórax

Descripción de hallazgos:
Aorta torácica de calibre normal, permeable, sin imágenes de disección. Grandes vasos mediastínicos de configuración habitual. No se observa linfonodos mediastínicos aumentados de tamaño. Arbol traqueobronquial principal permeable, de calibre normal. Pulmones moderadamente insuflados. En la base pulmonar izquierda se observa fenómenos hipoventilatorios y un pequeño foco de condensación de base pleural con necrosis y una pequeña cavitación central. No se observan signos de derrame pleural ni neumotórax. Corazón de tamaño normal, sin signos de derrame pericárdico.

Impresión:
Examen sin imágenes que sugieran disección aórtica. Pequeño foco de condensación pulmonar en la base izquierda, asociado a algunos fenómenos hipoventilatorios, que puede corresponder a un émbolo séptico como primera posibilidad diagnóstica.